Hallazgos: Árbol traqueo-bronquial principal permeable. No se observa imágenes de condensaciones. Imágenes aisladas de enfisema centrolobulillar bilateral y engrosamiento septal focal basal posterior izquierdo, sin cambios. Pequeños nódulos cisural menor derecho de 2 mm (imagen 193 serie I) y subpleural del segmento lateral del lóbulo medio (imagen 233), de 3 mm, ambos sin cambios. Persiste nódulo en vidrio esmerilado de 6 mm en el segmento lateral del lóbulo medio (imagen 238). Nódulo de 3 mm en el LID que no era evidente en estudios anteriores (imagen 351) Corazón de tamaño normal. Grandes vasos mediastínicos de trayecto y calibre normales. No se observa linfonodos mediastínicos mayores de 10 mm. Esqueleto torácico sin lesiones traumáticas ni infiltrativas evidentes. Espondilosis dorsal leve. Reservorio pectoral izquierdo con catéter con extremo distal proyectado en aurícula derecha.
Impresión: Aparición de un pequeño nódulo pulmonar en el lóbulo inferior derecho. El resto los nódulos visualizados previamente no presentan cambios.